Hallazgos:
Árbol traqueobronquial permeable, con leve engrosamiento bronquial de similar magnitud del estudio previo. Pulmones adecuadamente insuflados, sin imágenes de condensación. Áreas de parénquima de menor atenuación sin cambios. Nódulo sólido de 5 mm, de contornos lobulados en segmento medial del lóbulo medio (imagen 201). Nódulo sólido de 4 mm en lóbulo inferior derecho (imagen 235). Opacidades centrolobulillares en lóbulo medio e inferior derecho. Dos granulomas calcificados en segmento posterior del lóbulo superior y superior del lóbulo inferior derechos, sin cambios. Bandas atelectásicas en lóbulo superior derecho, en língula ni en segmentos basales bilaterales. Superficies pleurales y pericárdicas sin alteraciones. Corazón de tamaño normal. Ateromatosis coronaria. Tronco arterial pulmonar aumentada de calibre, mide 38 mm de diámetro. la aorta ascendente mide 37 mm. Aorta de calibre conservado, con placas de ateromatosis en el arco y en aorta descendente. No se observan linfonodos mediastínicos aumentados de tamaño. Espondilosis dorsal. No se observan lesiones destructivas en el esqueleto torácico.

Impresión:
Nódulos pulmonares de aspecto inespecífico, sin cambios respecto a estudio previo. signos de hipertensión pulmonar. Ateromatosis aórtica y coronaria.